INFORME DE TC DE TÓRAX

ANTECEDENTES CLÍNICOS:
Hepatitis isquémica. Se compara con tomografía del 20 de enero de 2017.

DESCRIPCIÓN DE HALLAZGOS:
Tubo traqueal a 24 mm de la carina. Ocupación completa del lumen del bronquio lobar inferior izquierdo con contenido hipodenso, posiblemente secreciones. Persiste engrosamiento septal liso pulmonar bilateral asociado a opacidades en vidrio esmerilado mal definidas. Foco de condensación que compromete gran parte del lóbulo inferior derecho. Algunas opacidades de relleno alveolar peribroncovasculares en el lóbulo medio, la opacidad periférica de leve menor tamaño. Atelectasia completa del lóbulo inferior izquierdo. Derrame pleural laminar derecho y moderado a izquierda, sin signos de organización. Corazón y vasos mediastínicos sin cambios. Catéteres centrales y sonda enteral sin cambios de posición. No se observa derrame pericárdico. Tubo de drenaje pleural derecho con extremo distal en el receso costofrénico posterior. Adenopatía subcarinal de 14 mm. Signos de edema del tejido adiposo subcutáneo de la pared torácica. Esqueleto torácico sin lesiones infiltrativas. Nódulo mamario izquierdo de 13 mm.

IMPRESIÓN:
Neumonía del lóbulo inferior derecho. Atelectasia lobar inferior izquierda, con signos de obstrucción bronquial por secreciones. Derrame pleural bilateral mayor a izquierda. Signos de edema pulmonar.